Hallazgos: Vía aérea principal permeable. Impactación mucosa de la vía aérea distal de los lóbulos superiores. No se observa focos de condensación ni nódulos pulmonares. Superficie pleural lisa, sin derrame. Grandes vasos mediastínicos de calibre normal. Placas de ateroma calcificadas parietales aórticas y en el origen de los troncos supraaórticos. Corazón de tamaño normal. No se observa derrame pericárdico. Calcificaciones en el trayecto de las arterias coronarias. No se observa adenopatías. Algunos linfonodos mediastínicos calcificados. Pequeña calcificación en el domo hepático. Gruesa calcificación mamaria izquierda. Esqueleto torácico sin lesiones destructivas.
Impresión: Sin evidencias de diseminación secundaria. Ateromatosis aortocoronaria.